TOMOGRAFÍA COMPUTADA DE TÓRAX
DESCRIPCIÓN DE HALLAZGOS: Árbol traqueobronquial principal permeable. Extensa imagen de condensación en LII, asociado a áreas de atenuación en vidrio esmerilado adyacente. Imagen cistoídea de 10 mm en el segmento superior del LID. No se observan nódulos sospechosos. Moderado derrame pleural bilateral mayor a derecha, sin signos de tabicación. Atelectasia parcial de los segmentos basales posterior y lateral del LID. Derrame pericárdico moderado. Aumento de calibre del tronco de la arteria pulmonar hasta 33 mm. Aorta de calibre y trayecto normal. Corazón de tamaño normal. Linfonodos paratraqueales superiores, inferiores, subaórticos, prevertebrales e hiliares izquierdos aumentados de tamaño, hasta 11 mm. No se observan lesiones óseas traumáticas ni destructivas en el esqueleto toráxico.
IMPRESIÓN DIAGNÓSTICA: Extensa condensación del lóbulo inferior izquierdo. Derrame pleural bilateral. Derrame pericárdico. Aumento de calibre del tronco de la arteria pulmonar. Linfonodos mediastínicos e hiliares izquierdos aumentados de tamaño.